Hallazgos: Examen técnicamente adecuado, con buena opacificación de la arteria pulmonar y sus ramas. Tronco de la arteria pulmonar de 23 mm de diámetro. Relación VD/VI < 1 Grandes vasos mediastínicos sin alteraciones. Adenopatía paratraqueal derecha de 11 mm en su eje menor y subcarinal de 10 mm en su eje menor. Corazón de tamaño normal. Superficies pleurales y pericardio sin alteraciones. Árbol traqueo-bronquial principal permeable. Pulmones adecuadamente insuflados, sin imágenes de condensación. Enfisema paraseptal y centrilobulillar de predominio en lóbulos superiores. Esqueleto torácico sin lesiones.
Impresión: Examen negativo para Tep Adenopatías mediastínicas. Enfisema pulmonar